TC de tórax
Descripción de hallazgos: Tráquea y bronquios principales permeables. No se identifican focos de condensación ni nódulos pulmonares de aspecto sospechoso. Corazón de tamaño normal. Grandes vasos mediastínicos de calibre y trayecto conservados. Superficies pleurales y pericardio sin alteraciones. No se identifican adenopatías mediastínicas. Esqueleto torácico sin lesiones agresivas evidentes. Disminución difusa de la densidad hepática.
Impresión: Estudio torácico sin hallazgos patológicos significativos. Esteatosis hepática.